INFORME DE TC DE TÓRAX
HALLAZGOS: Adecuado contraste de la arteria pulmonar y sus ramas. En la rama para el segmento anterior del lóbulo superior izquierdo se observa imagen lineal hipodensa fina, sin dilatación del vaso ni obstrucción del flujo hacia distal, que mas bien
IMPRESIÓN: Tronco arterial pulmonar de calibre normal. Corazón de tamaño normal, no se observa derrame pericárdico. Aorta torácica de calibre normal. No se observa adenopatías. Dilatación del esófago torácico, con leve contenido de retención. No se observa derrame pleural. Vía aérea principal permeable. Cavidad aérea de pared fina del lóbulo superior izquierdo, con retracción del parénquima adyacente, de menor tamaño que en examen previo, mide 62 mm en su eje mayor versus 76 mm, no presenta contenido en su interior. No se observa focos de condensación ni nódulos pulmonares de carácter sospechoso. Sin lesiones óseas de carácter destructivo.